Tomografía computada de tórax
Descripción de hallazgos: Artefacto de movimiento que limita parcialmente examen. Árbol traqueobronquial principal permeable. No se identifican focos de condensación ni nódulos mayores de 5 mm. Tres pequeños nódulos de entre 2 y 4 mm en lóbulo superior izquierdo, inespecíficos. Bandas atelectásicas en lóbulo superior izquierdo, lóbulo medio, língula y lóbulo inferior izquierdo. Opacidades subpleurales lineales y en vidrio esmerilado en el aspecto posterior de ambos lóbulos inferiores, que pudieran ser por hipoinsuflación. Corazón de tamaño en límite normal, con numerosas calcificaciones coronarias y cambios postquirúrgicos de revascularización miocárdica. Aorta torácica con moderada ateromatosis mixta, presenta placas hipodensas de superficie irregular en segmento torácico descendente. Los troncos supraaórticos también muestran placas ateromatosas mixtas, siendo más significativas en el origen de la arteria subclavia derecha la cual como variante es aberrante y de curso retroesofágico. Esta placa parece determinar una estenosis de al menos un 50% del lumen vascular. Pericardio fino, sin derrame. Superficies pleurales sin alteraciones. Linfonodos mediastínicos e hiliares menores de 10 mm. Calcificación en linfonodo hiliar derecho. Esqueleto torácico sin lesiones agresivas evidentes. Glándula tiroides de aspecto heterogéneo y con nódulos hipodensos.
Impresión: Enfermedad ateromatosa de vasos coronarios y cambios post quirúrgicos de revascularización miocárdica. Ateromatosis aórtica y de vasos supraaórticos, con placas de aspecto irregular en aorta descendente y estenosis en origen de subclavia derecha aberrante. Opacidades en el aspecto posterior de ambos campos pulmonares, posiblemente por hipoinsuflación. Parece poco probable un compromiso inflamatorio infeccioso. Nódulos tiroideos.